Informe de TC de tórax

Hallazgos:
Examen técnicamente adecuado, con buena opacificación de la arteria pulmonar y sus ramas. No se observan defectos de llene en el árbol arterial pulmonar compatibles con trombos. Tronco de la arteria pulmonar de 27 mm de diámetro. La aorta ascendente mide 32 mm de diámetro. Cámaras cardiacas de tamaño conservado, con relación VD/VI < 1. Elongación de la aorta torácica y de vasos supra aórticos. No se observan linfonodos mediastínicos aumentados de tamaño. Superficies pleurales y pericardio sin alteraciones. Árbol traqueo-bronquial principal permeable. Múltiples imágenes de árbol en brote presentes en segmento posterior del lóbulo superior derecho, lóbulo medio y ambos lóbulos inferiores, observándose además algunas imágenes cavitadas de pared gruesa, en el segmento posterior, del lóbulo inferior derecho. Se asocia a este hallazgo engrosamiento de las paredes para los bronquios segmentarios de ambos lóbulos inferiores y língula, observandose en esta última algunas bronquiectasias varicosas y un pequeño foco de condensación. Se observan además múltiples nódulos pulmonares, a mencionar: - Nódulo de 17 mm, de distribución periférica, en el segmento inferior de la língula, adyacente a este se observa otro nódulo de 9 mm. - Nódulo cavitado de 13 mm en el segmento apical del lóbulo superior derecho, donde también se observa otros dos nódulos de 7 y 5 mm - Dos nódulos de 7 y 5 mm en el segmento lateral del lóbulo medio. Esqueleto torácico sin lesiones traumáticas ni infiltrativas evidentes. Escoliosis dorso lumbar de convexidad derecha. Nódulo de 4 mm en el lóbulo tiroideo izquierdo, el cual puede caracterizarse de mejor manera con ultrasonido.

Impresión:
Examen sin evidencias de tromboembolismo pulmonar. Los hallazgos descritos en el parénquima pulmonar impresionan en contexto de un proceso inflamatorio-infeccioso. Dentro de los diagnosticos diferenciales, se sugiere descartar TBC. Nódulos pulmonares bilaterales de naturaleza indeterminada. Elongación de la aorta torácica y de vasos supra aórticos. Escoliosis dorso lumbar de convexidad derecha.